TC de tórax
Hallazgos: No se observan nódulos pulmonares sospechosos de implantes secundarios. Tenue enfermedad pulmonar intersticial con progresión significativa al comparar con estudio previo, que se caracteriza por opacidades lineales e irregulares de predominio periférico, asociadas a aumento de atenuación en vidrio esmerilado, sin evidencias de panalización y con algunas bronquiectasias por tracción. Su distribución no tiene predominio definido. No se observa derrame pleural. Grandes vasos mediastínicos de trayecto y calibre conservado. Corazón de tamaño normal. Pericardio sin alteraciones. Linfonodos hiliares y mediastínicos de tamaño normal. No se observan lesiones óseas destructivas.
Impresión diagnóstica: Examen sin hallazgos sugerentes de diseminación secundaria del tórax. Signos de enfermedad pulmonar intersticial con evidencias de significativa progresión al comparar con estudio previo, sin características típicas de UIP, que plantea el diagnóstico diferencial con causas secundarias y NSIP.